Tomografía computada de tórax

Hallazgos:
Examen técnicamente adecuado, con buena opacificación de la arteria pulmonar y sus ramas. Pequeño defecto de llenado central en rama subsegmentaria basal posterior del lóbulo inferior derecho, discretamente dilatada. Tronco de la arteria pulmonar de calibre normal ( 25 mm de diámetro). Cámaras cardiacas de tamaño conservado, con relación VD/VI < 1. No se observa derrame pericárdico. Grandes vasos mediastínicos sin alteraciones. No se observan linfonodos mediastínicos aumentados de tamaño. Superficies pleurales sin alteraciones. Árbol traqueo-bronquial principal permeable. Leve dilatación bronquial y bronquiolar difusa hacia segmentos basales de lóbulos inferiores. Focos de vidrio esmerilado y relleno alveolar periféricos, en todos los lóbulos, con morfología en bandas subpleurales y áreas de respeto subpleural. Esqueleto torácico sin lesiones de aspecto agresivo. Cambios degenerativos de columna dorsal.

Impresión:
Trombo en rama subsegmentaria del LID No se observa signos de sobrecarga del VD.. Focos de vidrio esmerilado y relleno alveolar multifocal, compatible con neumonía por COVID 19.